Descripción de hallazgos: Árbol traqueo-bronquial principal permeable. No se observa imágenes de condensación. Bandas atelectásicas en la língula. Nódulos pulmonares derechos de distribución aleatoria, de los que destaca un nódulo pulmonar sólido de 5 mm en el segmento apical de LSD (Imagen 76). Otro nódulo cavitado de 20 mm de bordes mal definidos en el segmento anterior de LSD. (Imagen 118) Nódulo solido espiculado de 21 mm ubicado en el borde paracisural del segmento superior del lóbulo inferior derecho (Imagen 124). Nódulos pleurales derechos ubicados en la cisura mayor y menor de hasta 6 mm. Corazón de tamaño normal. Grandes vasos mediastínicos de calibre y trayecto normales. Ateromatosis cálcica aórtica, de vasos supraorticos, y coronarios. Linfonodo paratraqueal inferior derecho mide 9 mm. No se observa otros linfonodos mediastínicos ni axilares aumentados de tamaño. Fractura con acuñamiento anterior de cuerpo vertebral T12, asociado a esclerosis e irregularidad de la cortical de los platillos vertebrales. Resto de esqueleto torácico sin lesiones traumáticas ni infiltrativas. Mastectomía derecha. Imagen hipodensa de 41 mm de aspecto quístico renal izquierda.
Impresión: Nódulos pulmonares derechos de aspecto neoplásico que por los antecedentes pueden corresponder a metástasis. No se puede descartar un primario pulmonar (morfología y la asimetría del compromiso). Nódulos pleurales derechos que sugiere un compromiso secundario inicial. Fractura por aplastamiento de T12. Ateromatosis cálcica aortocoronaria.